Tomografía computada de tórax

Hallazgos:
Vía aérea principal permeable. Algunas imágenes de impactación mucosa en la vía aérea distal. No se observa focos de condensación. Foco de relleno alveolar periférico en el segmento anterior del lóbulo superior izquierdo, donde antes era visible un pequeño foco de vidrio esmerilado. Persiste el engrosamiento septal y fino retículo periférico bibasal, el cual ha aumentado discretamente hacia las bases pulmonares al comparar con estudio previo. No se han agregado nódulos pulmonares de aspecto sospechoso. No se observa derrame pleural ni pericárdico. Grandes vasos mediastínicos permeables y de calibre normal. Corazón de tamaño conservado. Estabilidad del tamaño de los linfonodos hiliares, mamarios internos y de las pequeñas adenopatías mediastínicas. Reservorio de quimioterapia pectoral derecho, con extremo del catéter en vena cava superior. Lesiones escleróticas vertebrales dorsales, sin cambios significativos. No han aparecido nuevas lesiones óseas evidentes. Nódulo sólido mamario derecho de 10 mm, sin cambios.

Impresión:
Signos de enfermedad pulmonar intersticial que han aumentado discretamente, compromiso posiblemente relacionado a quimioterapia. El foco de relleno alveolar periférico, dado su evolución, puede corresponder a un pequeño foco de neumonía organizada. Resto sin cambios significativos.